Hallazgos:
Árbol traqueo-bronquial principal permeable. No se observan imágenes de condensación. Nódulo subsólido de 6 mm en el segmento anterior del LSI (imagen 78). Nódulo sólido de 5 mm, adyacente a un vaso, en el segmento basal anteromedial del LII (imagen 131). Ambos no presentan cambios con respecto a examen previo. Superficies pleurales y pericardio sin alteraciones. Corazón de tamaño normal. Grandes vasos mediastínicos de trayecto y calibre normales. No se observan linfonodos mediastínicos aumentados de tamaño. Algunos cambios degenerativos en columna dorsal. Incidentalmente, se observa diminución de la densidad hepática en forma difusa.

Impresión:
Nódulos pulmonares estables en tamaño en 8 años (criterio de benignidad). Esteatosis hepática.